Informe de TC de tórax
Hallazgos: Árbol traqueo-bronquial principal permeable. Numerosos quistes pulmonares bilateralescon contenido aéreo, de hasta 20 mm de diámetro. Atelectasias subsegmentarias en LM y língula, asociadas a bronquiectasias cilíndricas e impactación mucosa de bronquios subsegmentarios. Tambien se observa bronquiectasias cilíndricas en el segmento posterior del LSD y superior del LID. Nódulos pulmonares sólidos nódulos de 4 mm en el lobulo inferior izquierdo (imagen 99 y 100). Superficies pleurales y pericardio sin alteraciones. Corazón de tamaño normal. Grandes vasos mediastínicos de trayecto y calibre normales. El tronco de la arteria pulmonar mide 27 mm. Algunos linfonodos mediastínicos e hiliares calcificados. Cambios degenerativos en esqueleto torácico sin lesiones traumáticas ni infiltrativas evidentes.
Impresión diagnóstica: Enfermedad quística pulmonar , en contexto de diagnóstico de referencia. Pequeños nódulos pulmonares de naturaleza indeterminada. Enfermedad de la vía aérea caracterizada por bronquiectasias e impactación mucosa de bronquios subsegmentarios.